Informe de TC de tórax
Antecedentes clínicos de Tu facial izquierdo en control. No se dispone de tomografías previas. Hallazgos. Tráquea y bronquios permeables. Bronquiectasias cilíndricas en el lóbulo medio, língula y lóbulos inferiores. Ascenso de cúpula diafragmática izquierda. No se identifica áreas de condensación. Nódulo pulmonar sólido de 3 mm en el segmento anterior de lóbulo superior derecho (imagen 119) y otro nódulo paracisural en el segmento basal anterior del lóbulo inferior derecho de 7 mm. Atelectasias en banda bibasales. No hay evidencias de derrame pleural. Pequeña hernia de Bochdalek posterolateral izquierda con contenido adiposo. Corazón de tamaño normal. Pequeñas placa de ateroma calcificada en DA. Arteria pulmonar de calibre conservado. Aorta calibre normal, elongada, con placas de ateroma calcificadas. No se identifica adenopatías en mediastino. Linfonodos hiliares derechos de hasta 9 mm. Hernia hiatal por deslizamiento, con fondo gástrico ascendido al tórax. No se identifica lesiones óseas destructivas. Pequeña calcificación en ligamento interapofisario dorsal alto.
Impresión diagnóstica: Pequeños nódulos pulmonares derechos de naturaleza indeterminada. Adenopatías hiliares derechas. Hernia hiatal. Ateromatosis aortocoronaria.